TC de tórax
Hallazgos: Artefacto de movimiento que limita parcialmente el estudio. Vía aérea principal permeable. No se observa focos de condensación ni nódulos sospechosos. Fina banda parenquimatosa fibrocicatricial apical derecha con pequeños engrosamientos nodulares. Pequeños nódulos calcificados bilaterales, benignos. Leve enfisema centroacinar y paraseptal. Banda atelectásica basal derecha y tenue vidrio esmerilado subpleural posterior del LID de aspecto hipoventilatorio. Superficies pleurales y pericardio sin alteraciones. Corazón de tamaño normal. Calcificaciones coronarias y del plano valvular aórtico. Grandes vasos mediastínicos de calibre normal. Placas calcificadas parietales aórticas y en troncos supraaórticos. No se observa linfonodos mediastínicos aumentados de tamaño. Algunos parcialmente calcificados. Tampoco se identifica lesiones óseas de aspecto agresivo.
Impresión: Sin evidencia de diseminación torácica. Leve enfisema pulmonar. Banda fibrocicatricial apical derecha. Ateromatosis aortocoronaria y supraaórtica. Degeneración esclerótica valvular aórtica.